Informe de TC de tórax

Hallazgos:
Examen con artefacto de movimiento respiratorio. Árbol traqueo-bronquial principal permeable. No se observa foco de condensación ni nódulos sospechosos. Nódulos pulmonares derechos calcificados, benignos. Atelectasia subsegmentaria en lóbulo medio. Leve derrame pleural bilateral. Corazón de tamaño aumentado, con dilatación de la aurícula izquierda. No se observa derrame pericárdico. Grandes vasos mediastínicos de calibre conservado. Ateromatosis aórtica, de vasos supraaórticos y coronarias. No se observan linfonodos mediastínicos mayores de 10 mm. Linfonodo hiliares derechos calcificados. Dilatación esofágica difusa. Esqueleto torácico sin lesiones destructivas. Cambio degenerativos dorsales. Posible secuela traumática del tercio proximal del cuerpo del esternón.

Impresión diagnóstica:
Leve derrame pleural bilateral. Dilatación de aurícula izquierda. Ateromatosis aortocoronaria. Dilatación esofágica.